Hallazgos:
Árbol traqueo-bronquial principal permeable. Nódulo heterogéneo de 24 mm de diámetro mayor en relación a la cisura menor y con extensión hacia el lóbulo medio, con tabiques parcialmente definidos en su interior y densidad promedio de 40 UH. No se observan otros nódulos pulmonares ni focos de condensación. Gruesas bandas parenquimatosas de aspecto cicatricial - postquirúrgico en el pulmón derecho. Superficies pleurales y pericardio sin alteraciones. Aorta torácica y arteria pulmonar de calibre conservado. Corazón de tamaño normal. En el mediastino posterior y en estrecha relación con la aorta descendente, tercio inferior del esófago y en la pared posterior de la aurícula derecha se observa una lesión quística lobulada, de mayor diámetro cefalocaudal, de pared definida y con lóculos en su interior separados por finos tabiques, compatible con un quiste hidatídico. Sus medidas son 59 x 61 x 93 mm en sus ejes AP, transverso y cefalo-caudal respectivamente. El límite superior se encuentra a la altura del nacimiento de las venas pulmonares y el límite inferior de la lesión alcanza las cercanías del hiato esofágico No se observan linfonodos mediastínicos aumentados de tamaño. Esqueleto torácico sin lesiones infiltrativas.

Impresión diagnóstica:
Hallazgos compatibles con quiste hidatídico pulmonar derecho y de mediastino posterior